Descripción de hallazgos:
Árbol tráqueo bronquial principal permeable. Bronquiectasias en el segmento anterior del lóbulo superior izquierdo. No se observa focos de condensación. Nódulos pulmonares bilaterales, algunos calcificados, el mayor de 7 mm. sólido en el segmento basal lateral del lóbulo inferior derecho. Superficies pleurales y pericardio sin alteraciones. Corazón de tamaño normal. Grandes vasos mediastínicos de calibre y trayecto habituales. No se observan linfonodos hiliares ni mediastínicos mayores a 10 mm. Esqueleto torácico sin lesiones destructivas. Imágenes escleróticas en cabeza humeral derecha y en la quinta costilla izquierda, probablemente focos de enostosis. Dos imágenes quísticas de hasta 30 mm. hepáticas.

Impresión diagnóstica:
Bronquiectasias en el lóbulo superior izquierdo, probablemente secuelares.